TC de tórax

Hallazgos:
Árbol traqueo-bronquial principal permeable. Pulmones adecuadamente insuflados, sin imágenes de condensación. Nódulo pulmonar de 4 mm en el segmento anterior el lóbulo superior derecho (imagen 132) y de 3 mm en el segmento basal posterior del lóbulo inferior izquierdo (imagen 250). Pequeños nódulos bilaterales de 2 mm, algunos calcificados, benignos y dos nódulos cisurales, con aspecto de linfonodos intrapulmonares. Todos los nódulos descritos no presentan cambios respecto a examen previo. No han aparecido otros nódulos. No se identifica derrame pleural. Corazón de tamaño normal. Pericardio sin alteraciones. Grandes vasos mediastínicos de trayecto y calibre normales. No se observan linfonodos mediastínicos aumentados de tamaño. Tiroides de aspecto normal. Esqueleto torácico sin lesiones traumáticas ni infiltrativas evidentes. En el mediastino anterior se observa tejido tímico. Disminución difusa de la densidad hepática.

Impresión:
Pequeños nódulos pulmonares bilaterales, sin cambios. Esteatosis hepática difusa.